Antecedentes clínicos: Dolor torácico súbito transfixiante, sospecha de síndrome aórtico agudo.
Hallazgos: Aorta torácica permeable y de calibre normal. No se observa flap de disección, hematoma intramural ni cambios inflamatorios del tejido adiposo adyacente. Orígenes de los troncos supraaórticos, tronco celíaco, arteria mesentérica superior y arterias renales permeables. El origen de las arterias coronarias impresiona normal. Corazón de tamaño conservado. No se observa derrame pericárdico. Tronco de la arteria pulmonar de calibre normal, sin trombos en sus ramas principales. No se observa derrame pleural. No se identifica adenopatías. Nódulo hipodenso tiroideo derecho de aproximadamente 16 mm. Vía aérea principal permeable. No se observa focos de condensación. Nódulo pulmonar sólido de 6 mm en el segmento posterior del lóbulo superior derecho (imagen 113). No se observa lesiones óseas destructivas. Cambios degenerativos vertebrales multisegmentarios, con acuñamiento anterior del cuerpo vertebral T9. Disminución difusa de la densidad hepática.
Impresión: Sin evidencias de síndrome aórtico agudo. Nódulo pulmonar de lóbulo superior derecho, de naturaleza indeterminada. Acuñamiento vertebral dorsal inferior. Esteatosis hepática difusa.